TC DE TÓRAX

HALLAZGOS:
Ascenso gástrico retroesternal. En mediastino posterior se observa una colección de gas con algunos finos tabiques en su interior en la zona donde se ubicaba el esófago nativo Derrame pleural encapsulado bilateral, con gas en su interior. A derecha el lóbulo se localiza predominantemente en el seno costofrénico posterior y paravertebral. A izquierda el lóculo es posterior y se extiende desde aproximadamente el arco aórtico hacia el seno costofrénico posterior. Ambas colecciones pleurales se observan comunicadas entre sí a través de mediastino posterior. En los pulmones se observan focos de condensación posiblemente por atelectasia pasiva en los segmentos basales inferiores de ambos lóbulos inferiores. En el lóbulo medio y en la língula se observa un patrón de tipo reticular con discreta dilatación de las estructuras bronquiales lo que sugiere un cuadro en organización. Cámaras cardíacas discretamente aumentadas de tamaño. Vasos mediastínicos sin alteraciones, salvo abundantes placas calcificadas en las paredes aórticas.